Tomografía computada de tórax

Descripción de hallazgos:
Vía aérea central permeable. Bronquiectasias arrosariadas en ambos lóbulos superiores asociadas a agrupamiento y estructuras bronco-vasculares y bronquiectasias por tracción en el contexto de opacidades reticulares gruesas peribronquiales. Extenso compromiso pulmonar caracteriza por aumento de la densidad del parénquima en vidrio esmerilado, de patrón heterogéneo, con algunas áreas de menor atenuación que parecen corresponder a áreas de atrapamiento aéreo y escasos focos de condensación periféricos en los lóbulos superiores. Al comparar con examen anterior de Enero no se observan cambios de significación en las alteraciones pulmonares descritas. No hay panalización ni nódulos pulmonares. No observa derrame pleural. Vena aorta y arteria pulmonar de calibre y trayecto normal. Corazón de tamaño normal. Linfonodos mediastínicos levemente aumentados de tamaño.

Impresión:
Enfermedad pulmonar difusa sin caracteres de especificidad, se sugiere estudio histológico.